Informe de TC de tórax
Hallazgos: Árbol tráqueo-bronquial principal permeable. Grandes vasos mediastínicos de trayecto y calibre normal. Pulmones hipoinsuflados. Foco de condensación en ambos lóbulos inferiores, en lóbulo medio y en el segmento lingular. Nódulo sólido de 7 mm en el segmento lateral del lóbulo medio. No se observa derrame pleural. No se observa linfonodos mediastínicos aumentados de tamaño. Corazón de tamaño normal.
Impresión diagnóstica: Múltiples focos de condensación que pueden estar en el contexto de diagnóstico de referencia. Nódulo pulmonar sólido del lóbulo medio, de naturaleza indeterminada.